Informe de TC de tórax
Hallazgos: Arbol tráqueo bronquial principal permeable. Se observa un patrón reticular de predominio periférico y basal, simétrico, que compromete las regiones subpleurales y ángulos costofrénicos, con marcada panalización. También se observan bronquiectasias por tracción en lóbulos inferiores y en menor medida en lóbulos superiores. Además se observan bronquiectasias cilíndricas y varicosas en ambos pulmones, algunas de ellas no relacionadas con las áreas de fibrosis. Nódulo de 3 mm en el segmento posterior del lóbulo superior derecho. Nódulo de 3 mm en el segmento apicoposterior izquierdo del lóbulo superior izquierdo. Nódulo de 3 mm en el segmento superior del lóbulo inferior izquierdo. Corazón de tamaño normal. Aorta y vena cava superior de calibre normal. Ateromatosis cálcica aórtica y coronaria, mayor en arteria coronaria izquierda. Calcificaciones en el anillo valvular aórtico. Se observan linfonodos mediastínicos aumentados de tamaño, el mayor de ellos para-aórtico izquierdo de 15 mm. No se observa neumotórax ni derrame pleural.
Impresión: Enfermedad pulmonar intersticial difusa concordante con patrón de UIP. Bronquiectasias bilaterales. Pequeños nódulos pulmonares bilaterales de aspecto indeterminado. Ateromatosis cálcica coronaria y aórtica.